Hallazgos: Vía aérea central permeable. Leve engrosamiento de las paredes bronquiales en forma difusa. Tapones mucosos subsegmentarios. No se observa imágenes de condensación ni nódulos sospechosos. Nódulos menores de 3 mm en segmento apical del LSD (imágenes 111 y 116) apicoposterior del LSI (imagen 123), sugerentes de tapones musosos. Enfisema paraseptal substancial y centroacinar confluente. Superficies pleurales sin alteraciones. Dilatación del VI. Adelgazamiento e hipodensidad de pared anterolateral y apical del miocardio del VI. Calcificaciones coronarias. Calcificación intracavitaria del VI en relación a músculo papilar inferior. Pericardio fino. Leve dilatación de aorta ascendente hasta 38 mm y tronco de arteria pulmonar de 33 mm. Ateromatosis aórtica y de troncos supraaórticos. No se observa adenopatías mediastínicas. Tampoco se identifica lesiones óseas de aspecto agresivo. Secuelas de fracturas costocondrales del 7mo y 9no arco izquierdos y 7mo derecho.
Impresión diagnóstica: Sin evidencia de diseminación torácica. Severo enfisema pulmonar. Secuela de infarto miocárdico con dilatación secundaria del VI. Leve dilatación de la aorta ascendente y de la arteria pulmonar. Ateromatosis aortocoronaria y supraaórtica.